INFORME DE TC DE TÓRAX

HALLAZGOS:
Tráquea y bronquios principales permeables. Ambos lóbulos pulmonares inferiores se observan condensados prácticamente en su totalidad, salvo por pequeñas áreas respetadas especialmente de los segmentos superiores. Focos parchados de condensación del lóbulo medio y ambos lóbulos superiores, de menor cuantía. Extensas áreas de opacidad en vidrio esmerilado en lóbulo medio y lóbulos superiores, en menor magnitud en el LSD. Áreas de respeto subpleural bilaterales. No se observan imágenes nodulares mayores de 4 mm. Pleuras y pericardio normales. Corazón de tamaño normal. Grandes vasos mediastínicos de calibre y trayecto conservado. Ateromatosis aorto coronaria. Linfonodos paratraqueales derechos de hasta 11 mm en su eje menor. Linfonodos pre vasculares de hasta 9 mm en su eje menor. Resto de linfonodos mediastínicos e hiliares menores de 10 mm en su eje menor. Esqueleto torácico sin lesiones infiltrativas ni traumáticas evidentes. Sonda enteral con extremo distal en estómago. Catéter venoso central yugular interno derecho, con extremo distal en vena cava superior. Tubo traqueal con extremo distal a 46 mm de la carina. Alambre de esternorrafias alineados. El segundo alambre en dirección cráneo caudal presenta dos fracturas.

IMPRESIÓN DIAGNÓSTICA:
Ambos pulmones con extensas áreas de condensación y vidrio esmerilado, concordante con el diagnóstico de neumonia por influenza. Ateromatosis aorto coronaria.